Tomografía computada de tórax

Hallazgos:
Árbol traqueo-bronquial principal permeable, con algunas secreciones bronquiales en tráquea y bronquios principales derechos impactaciones mucosas de la vía aérea distal. El nódulo pulmonar del segmento basal posterior derecho mide 4 mm (Imagen 207). Pequeños nodulillos sólidos y subsólidos de hasta 4 mm en el pulmón derecho, también sin cambios. Disminución de volumen del pulmón izquierdo, con cambios de lobectomía superior y bandas atelectásicas basales. Atelectasia parcial del lóbulo medio. Pequeño quiste pulmonar aislado en el lóbulo inferior derecho. No se observa derrame ni engrosamiento pleural. Corazón de tamaño normal. Discreto derrame pericárdico, sin cambios. Grandes vasos mediastínicos permeables. Ateromatosis marginal de la aorta. No se observa linfonodos mediastínicos aumentados de tamaño. Esqueleto torácico sin lesiones traumáticas ni destructivas, con leves cambios degenerativos. Pequeña hernia hiatal, sin signos de complicación. Tiroides aumentada de tamaño.

Impresión:
Pequeños nodulillos pulmonares derechos sin variaciones. Resto sin cambios.